Tomografía computada de tórax
Antecedentes clínicos: Insuficiencia cardíaca versus infiltrado infeccioso.
Descripción de hallazgos: Tráquea y bronquios permeables. Leve engrosamiento bronquial central. Opacidades en vidrio esmerilado de distribución peribronquial y periférica, de distribución parcheada. No se observa engrosamiento intersticial significativo. Derrame pleural bilateral sin signos de loculación. Atelectasia pasiva adyacente en el parénquima. Aorta torácica y arteria pulmonar de calibre conservado. Corazón de tamaño normal. Linfonodos hiliares y mediastínicos sin alteraciones. Estructura ósea sin lesiones destructivas o infiltrativas.
Impresión diagnóstica: Opacidades en vidrio esmerilado parcheadas bilaterales de aspecto inflamatorio. No observo signos sospechosos de edema pulmonar. Derrame pleural bilateral.